TC de tórax

Hallazgos:
Examen limitado por artefacto de movimiento respiratorio. Tráquea y bronquios principales permeables, hay bronquios segmentarios basales del lóbulo inferior derecho con impactación mucosa. Derrame pleural derecho de moderada a severa cuantía, con densidad cercana al agua, el lóbulo inferior derecho se encuentra incompletamente atelectásico con un área hipodensa que compromete los segmentos basales, sin evidencias categóricas de un proceso expansivo a este nivel. No observo nódulos en el resto de los campos pulmonares. Linfonodos mediastínicos paratraqueales inferiores y en la región subcarinal de diámetro inferior a 10 mm. Signos de cirugía de revascularización miocárdica, con cerclaje de alambre esternal y puentes aortocoronarios-lima. Corazón aumentado globalmente de tamaño, dilatación biauricular y del seno coronario, en cuyo interior se ve un defecto de llene que pudiera corresponder a un pequeño trombo a este nivel (8-9 mm). Calcificaciones aórticas y coronarias. Arteria pulmonar de calibre normal.

Impresión:
Derrame pleural derecho moderado. La alteración descrita en el lóbulo inferior derecho plantea neumonia versus tromboembolismo subyacente, si bien no se vio defectos de llene categóricos de las ramas de la arteria pulmonar. Pequeño trombo en la desembocadura del seno coronario a la aurícula derecha. Cardiomegalia global. Ateromatosis cálcica de la aorta.